Hallazgos: Árbol traqueo-bronquial principal permeable. No se observa imágenes de condensación. Los nódulos pulmonares conocidos, uno de 3 mm y dos de 4 mm todos en el lóbulo superior izquierdo, sin variaciones en comparación con estudio previo (imágenes 104, 126 y 127 respectivamente). No han aparecido nuevos nódulos. Leve enfisema paraseptal y trazas de centroacinar, estable. No se observa derrame pleural ni pericárdico. Corazón de tamaño normal. Grandes vasos mediastínicos de calibre y trayecto conservados. No se observa adenopatías mediastínica ni hiliares. Esqueleto torácico sin lesiones óseas traumáticas ni infiltrativas. Reservorio de quimioterapia subcutáneo pectoral derecho, con extremo distal de catéter en unión cavo atrial.
Impresión: Estabilidad de los pequeños nódulos pulmonares izquierdos. Enfisema pulmonar leve.